HALLAZGOS:
Artefactos por movimiento respiratorio que limitan la caracterización de la estructura ósea y pulmonar. Tráquea y bronquios principales permeables, de calibre normal. Pulmones poco insuflados, con artefacto de movimiento. Sin condensación, nódulos, derrame pleural ni neumotórax. No se observa linfonodos mediastínicos mayores de 10 mm. Corazón de tamaño normal. Sin derrame pericárdico. Grandes vasos mediastínicos de trayecto y calibre normal. Calcificaciones parietales del arco aórtico y de vasos supraaórticos y coronarias. Cambios degenerativos de la columna tóraco-lumbar, no se observan rasgos de fracturas recientes.

IMPRESIÓN DIAGNÓSTICA:
Ateromatosis aortocoronaria y de vasos supraaórticos.